TC de tórax

Descripción de hallazgos:
Estudio con artefacto de movimiento, en estas condiciones; Traqueostomía con tubo traqueal, con extremo distal a 54 mm de la carina. Secreciones bronquiales en el LM y LID. Persisten los focos de condensación en el pulmón derecho, excavados en el lóbulo superior derecho y lóbulo medio, que han disminuido de tamaño. Ha aumentado levemente el componente de condensación adyacente a las áreas cavitadas en el lóbulo superior derecho y ha disminuido de volumen el segmento posterior. Ha disminuido la atelectasia-condensación en el lóbulo inferior derecho con presencia de focos de condensación peribronquiales y periféricos nodulares en este control. Se han resuelto algunas de las opacidades nodulares derechas. Persisten los pequeños nódulos inflamatorios izquierdos algo menos definidos, la pequeña condensación basal posterior izquierda y de la língula. Derrame pleural derecho de leve mayor cuantía y derrame laminar izquierdo. No se identifica neumotórax. Catéter venoso central derecho, con extremo distal en la unión cavo-atrial. Resto sin cambios significativos.

Impresión:
Disminución de las condensaciones pulmonares derechas, algunas de ellas excavadas. Compromiso inflamatorio de la vía aérea distal sin cambios significativos. Derrame pleural derecho de leve mayor cuantía y derrame laminar izquierdo.